Tomografía computada de tórax
Hallazgos: Árbol traqueo-bronquial principal permeable. La masa bronquial cilíndrica en segmentos basales del lóbulo inferior derecho, sin cambios inflamatorios. No se observa focos de condensación. Se observan 2 micronódulos calcificados en lóbulo inferior derecho y 1 en lóbulo inferior izquierdo. Dilatación bronquial en ambos lóbulos inferiores. Corazón de tamaño normal. Grandes vasos mediastínicos de trayecto y calibre conservados. Coronarias con calcificaciones parietales. No se observa linfonodos mediastínicos mayores a 10 mm de diámetro. No se identifica lesiones traumáticas ni infiltrativas en esqueleto torácico. Pequeña hernia diafragmática posterior derecha, sugerente de hernia de Bochdalek. Prótesis humeral derecha con signos de luxación y osteólisis de la región glenoidea.
Impresión: Bronquiectasias cilíndricas basales derechas. Sin otros hallazgos patológicos significativos.